Antecedentes: Examen preoperatorio.
Descripción de hallazgos: Tráquea y bronquios permeables. No se observan focos de condensación o nódulos mayores de 3 mm. No se observa derrame pleural. Aorta torácica y arteria pulmonar de calibre conservado. Placas de ateroma cálcicas en la pared aórtica y arterias coronarias. En la aorta ascendente no se observan placas de calcio. Corazón de tamaño normal. No se observan adenopatías hiliares o mediastínicas. Linfonodos cervicales inferiores y axilares normales. Estructura ósea sin lesiones destructivas o infiltrativas.
Impresión: Aterosclerosis aórtica y coronaria.